INFORME DE TC DE TÓRAX

HALLAZGOS:
Vía aérea central principal permeable. No se observan focos de condensación pulmonar. Opacidad parenquimatosa y banda atelectásica basal izquierda de aspecto cicatricial, con bronquiolectasias por tracción, sin cambios. Se han agregado pequeñas bronquiectasias cilíndricas en relación a bandas atelectásicas en segmentos apical del lóbulo superior derecho y en segmento basal posterior del lóbulo inferior derecho. Opacidades nodulares sólidas de 7 y 8 mm en el segmento superior del lóbulo inferior derecho y en segmento superior del lóbulo inferior izquierdo (imágenes 135 y 174 respectivamente), con el aspecto de linfonodos intrapulmonares, sin cambios. Pericardio sin alteraciones. No se observa derrame pleural. Corazón de tamaño normal. Grandes vasos mediastínicos de trayecto y calibre conservados. Placas parietales calcificadas en aorta y vasos supraaórticos. No se identifica linfonodos mediastínicos aumentados de tamaño. No se observan lesiones de aspecto agresivo en el esqueleto óseo torácico. Ausencia quirúrgica de un segmento del arco anterior de la sexta costilla izquierda.

IMPRESIÓN:
Bandas parenquimatosas bilaterales de aspecto atelectásico asociadas a pequeñas bronquiectasias cilíndricas. Opacidad cicatricial basal izquierda, sin cambios. Nódulos pulmonares con aspecto de linfonodos intrapulmonares, sin cambios. Ateromatosis aórtica y de vasos supraaórticos.